Tomografía computada de tórax

Hallazgos:
Tráquea y bronquios fuentes permeables. Masa sólida con una gran cavitación central, de límites mal definidos, que mide aproximadamente 66 x 31 mm, ubicada en el lóbulo superior izquierdo, asociada a múltiples pequeñas áreas nodulares peribroncovasculares y centrolobulillares, algunas con distribución en arbol en brote hacia la región posterior. Pequeño foco de relleno alveolar en segmento lingular inferior peribroncovascular asociado a vidrio esmerilado circundante. No se observa derrame pleural ni neumotórax. Grandes vasos mediastínicos de calibre conservado. Algunos linfonodos mediastínicos y axilares izquierdos menores de 10 mm. Corazón de tamaño normal. Leve cantidad de liquido pericárdico.

Impresión:
Masa cavitada en el lóbulo superior izquierdo, asociada a densidades nodulares centrolobulillares, que plantean como primera posibilidad diagnóstica etiología TBC. Leve derrame pericárdico.